Tomografía computada de tórax
Hallazgos: Se logra adecuado contraste a nivel de arteria pulmonar y ramas segmentarias. No se observan defectos de llenado sugerentes de trombos. Arteria pulmonar a nivel de la bifurcación de calibre normal. Aorta y troncos supraaórticos de calibre y trayecto normales. Calcificaciones parietales en arco aórtico . Cámaras cardiacas de tamaño normal, sin desviación de septo y con relación VD/VI menor a 1. Derrame pericárdico significativo de densidad cercana al agua. Árbol tráqueo-bronquial principal permeable. Pulmones bien insuflados, sin imágenes de condensación ni nódulos.fina atelectasia subsegmentaria izquierda. Laminar derrame pleural derecho. Linfonodos mediastínicos aumentados en número , de predominio paratraqueales, hasta 8mm de diámetro..
Impresión: Extenso derrame pericárdico asociado a linfonodos mediastínicos aumentados en número. Considerar pericarditis como diagnóstico diferencial. Ateroesclerosis cálcica de la aorta.